Hallazgos:
Dolor abdominal hipogástrico, masa anexial sólida derecha. Hallazgos. Vía aérea principal permeable. No se observa focos de condensación ni nódulos. No se observa derrame pleural. Grandes vasos mediastínicos permeables y de calibre normal. Placas de ateroma calcificadas parietales en la aorta. Corazón de tamaño normal. No se observa derrame pericárdico. Linfonodos mediastínicos de tamaño normal. Sin lesiones óseas de carácter agresivo. Tornillo en cabeza humeral izquierda.

Impresión diagnóstica:
Ateromatosis aórtica.